Hallazgos: Árbol traqueo bronquial principal permeable. Pulmones hipo insuflados. Atelectasia pasiva en segmentos basales de ambos lóbulos inferiores. Foco de relleno alveolar del segmento basal lateral del lóbulo inferior derecho, periférico, sin evidencias de cavitación. En el mediastino no se observa adenopatías. Aorta, arteria pulmonar de calibre normal, no se observa defecto de llene central en la arteria pulmonar. Corazón de tamaño normal. Mínimo derrame pleural derecho.
Impresión: Atelectasia bi basal, leve derrame pleural derecho, asociado a una condensación periférica que puede corresponder a un foco neumónico.